Tomografía computada de tórax

Hallazgos:
Artefacto de movimiento. Vía aérea principal permeable. No se observa imágenes de condensación. Fenómenos atelectásicos en el lóbulo inferior izquierdo y língula. No se observa derrame pleural ni neumotórax. Aorta ascendente aumentada de calibre hasta 41 mm. El tronco de la arteria pulmonar impresiona dilatada hasta 30 mm. pese a artefacto de movimiento. Corazón levemente aumentado de tamaño. Leve engrosamiento pericárdico difuso, sin derrame significativo. Linfonodos peri-esofágicos levemente aumentados de tamaño.

Impresión:
Aumento de calibre del tronco de la arteria pulmonar. Dilatación de aorta ascendente. Leve engrosamiento pericárdico. Cardiomegalia. Linfonodos peri-esofágicos levemente aumentados de tamaño.